Informe de TC de tórax

Hallazgos:
Árbol tráqueo bronquial principal permeable. Engrosamiento difuso de las paredes bronquiales. Ha aumentado de extensión y densidad el área de vidrio esmerilado del segmento posterior del lóbulo superior derecho. Un nódulo de este mismo segmento también ha aumentado discretamente de 13,5 a 15 mm. Una opacidad pulmonar focal con una imagen aérea redondeada en su interior del segmento basal lateral del lóbulo inferior izquierdo (imagen 104) también aumentado de tamaño de 13 a 15 mm. El nódulo del segmento anterior de lóbulo superior izquierdo (imagen 75) ha aumentado de 11 a 13 mm y ha aparecido tenue vidrio esmerilado en el parénquima distal. Las bronquiectasias por tracción y el restante compromiso intersticio - alveolar bilateral con nódulos se ha mantenido sin cambios significativos respecto a estudio previo. Enfisema centrolobulillar sin cambios. No se observa derrame pleural. Pericardio sin alteraciones. Corazón de tamaño normal. Disminución de calibre de la vena yugular interna derecha, que no estaba presente en examen previo. Restantes vasos del mediastino permeables y de calibre normal. Calcificaciones parietales aórticas. Linfonodos mediastinicos de similar número y tamaño respecto a estudio previo. Esqueleto torácico sin lesiones traumáticas ni infiltrativas evidentes. Reservorio subcutáneo pectoral izquierdo con catéter con extremo distal en vena innominada.

Impresión:
Aumento de tamaño de algunos nódulos pulmonares bilaterales y del vidrio esmerilado del lóbulo superior derecho, según lo descrito. Disminución de calibre de vena yugular interna derecha no presente estudio previo,¿trombosis?, hallazgo que puede ser caracterizado con ultrasonido. Resto sin variaciones significativas.